Hallazgos: Árbol traqueo-bronquial principal permeable. Ha disminuido significativamente en foco de relleno alveolar del segmento posterior del LSD. La condensación izquierda ha evolucionado a una condensación con atelectasia del LII. A atelectasia del segmento lingular inferior. Ha aumentado significativamente en el derrame pleural izquierdo y presenta signos de engrosamiento pleural y loculación hacia la región basal y lateral. Leve derrame pleural derecho. Atelectasia basal derecha de leve mayor cuantía. Pericardio sin alteraciones. Corazón aumentado de tamaño. Persisten múltiples adenopatías mediastínicas paratraqueales derechas y perivasculares, que miden hasta 12 mm, similares a control previo. Grandes vasos mediastínicos de trayecto y calibre normales. Espondilosis dorsal, esqueleto torácico sin lesiones destructivas evidentes.
Impresión: Derrame pleural izquierdo loculado sospechoso de un empiema. Condensación y atelectasia en el lóbulo inferior izquierdo Disminución significativa del foco de condensación del lóbulo superior derecho. Leve derrame pleural derecho y atelectasia basal.